Informe de TC de tórax
Hallazgos: Tráquea y bronquios de calibre normal, permeable. Pequeño divertículo traqueal. Suturas en lóbulo medio y lóbulo inferior derecho. Persiste patrón reticular fino de predominio periférico y en ambos lóbulos inferiores, asociado a bronquiectasias en lóbulo medio y en ambos lóbulos inferiores. No ha progresado respecto del control previo. Resolución parcial del componente en vidrio esmerilado. Algunos tapones mucoso aislados bronquiolares. Menor compromiso en vidrio esmerilado bibasales respecto del estudio previo. No se han agregado áreas de condensación ni lesiones nodulares pulmonares. Persiste leve atrapamiento aereo difuso. No se ha agregado derrame pleural. Corazón de tamaño normal. Arteria pulmonar de calibre normal. Aorta calibre y trayecto normales, con placas de ateroma calcificada en las paredes. Tronco vasculares supraaórticos con leve ateromatosis cálcica en origen. No se han agregado adenopatías en mediastino. Esófago no dilatado. Pared del tórax sin variación. No se identifican lesiones óseas. Cambios degenerativos de la columna dorsal.
Impresión diagnóstica: Enfermedad pulmonar intersticial bilateral con incipientes áreas de fibrosis, no muestra progresión respecto del control tomográfico previo. Disminución del componente en vidrio esmerilado.